Descripción de hallazgos: Tubo traqueal insinuándose a bronquio derecho. Traquea y bronquios principales permeables. Campos pulmonares bien expandidos Focos de condensación con broncograma aereo a nivel de los segmentos basales posteriores de forma bilateral. No se observa derrame pleural. Imágenes de árbol en brote a nivel de ambos campos pulmonares, distribuidos de forma difusa, Linfonodos mediastínicos aumentados en tamaño numero a nivel paraesofagico derecho, pretraqueales y en ventana aortopulmonar. Corazón de tamaño normal. Leve a moderada cantidad de derrame pericardico. .
Impresión diagnóstica: Los hallazgos descritos son compatibles con un cuadro infeccioso pulmonar multifocal. Leve a moderado derrame pericardico. .